TC de tórax

Hallazgos:
Vía aérea principal permeable. No se observa condensaciones ni nódulos de carácter sospechoso. Superficie pleural lisa, sin derrame. Dilatación de la raíz aórtica y de la aorta ascendente, mide 57 mm de diámetro transverso máximo. Algunas calcificaciones en el origen de los troncos supraaórticos y en el arco aórtico. No se observa calcificaciones en la aorta ascendente. Corazón aumentado de tamaño por dilatación del VI. Calcificaciones en los velos de la válvula aórtica, no se observa derrame pericárdico. Pequeñas calcificaciones en arterias coronarias. No se observaron adenopatías ni lesiones óseas de carácter agresivo. Distancia mínima de la tabla interna del esternón al pericardio de 8 mm, medido en el cuerpo distal.

Impresión:
Aneurisma de raíz aórtica y aorta ascendente. Ateromatosis aortocoronaria. Dilatación ventricular izquierda. Esclerosis valvular aórtica.